Informe de TC de tórax

Hallazgos:
Vía aérea principal permeable. Nódulo traqueal en su pared derecha con densidad partes blandas de 9 mm. Pulmones adecuadamente insuflados, sin imágenes de condensación. Se identifican cuatro nódulos sólidos pulmonares, el mayor de ellos mide 5 mm del segmento superior del lóbulo inferior izquierdo (imagen 127), otro en el segmento anterior del lóbulo superior derecho (imagen 183) y otros dos en lóbulo superior izquierdo (imágenes 116 y 187). Enfisema centroacinar moderado y paraseptal leve de predominio en lóbulos superiores. No se identifica derrame pleural ni neumotórax. Corazón de tamaño normal, sin derrame pericárdico. Grandes vasos mediastínicos de trayecto normal. Dilatación de la aorta ascendente hasta 44 mm. Ateromatosis parcialmente calcificada aórtica de vasos supraaórticos y arterias coronaria. No se observan adenopatías mediastínicas. Múltiples lesiones mixtas de predominio lítico expansivas en cuerpos vertebrales las de mayor tamaño y con compromiso del muro posterior en T6 y T9 de hasta 45 mm. Fractura del cuerpo vertebral de T1. Lesiones mixtas en parrilla costal, con fracturas en hueso patológico del segundo costal derecho y el segundo, tercer y sexto arcos costales anteriores a izquierda..

Impresión diagnóstica:
Nódulos pulmonares ni nódulo traqueal, indeterminada, que en el contexto posiblemente se trate de implantes secundarios. Compromiso metastásico difuso de la columna dorsal y de la parrilla costal con fracturas en hueso patológico de T1 y arcos costales anteriores descritos.